TC de tórax
Hallazgos: Árbol tráqueo-bronquial principal permeable. No se observan imágenes de condensación. Pequeños nódulos calcificados de 2 mm (2) en los lóbulos inferiores, benignos. No se observa derrame pleural. Grandes vasos mediastínicos de trayecto y calibre normales, con algunas placas de ateroma hipodensas en aorta descendente. Corazón de tamaño normal. No se observa linfonodos mediastínicos aumentados de tamaño.
Impresión: Examen sin evidencias de diseminación intratorácica de enfermedad de base. Ateromatosis aórtica.